INFORME DE TC DE TÓRAX

HALLAZGOS:
Árbol traqueo-bronquial principal permeable. No se observan imágenes de condensación. Nódulos pulmonares sólidos bilaterales de hasta 4 mm, sin cambios significativos. Enfisema paraseptal y centrolobulillar de predominio en ambos lóbulos superiores, sin cambios significativos. Superficie pleural y pericardio sin alteraciones. Corazón de tamaño normal. Grandes vasos mediastínicos de calibre y trayecto conservado. Ateromatosis calcificada aórtica. No se identifican linfonodos mediastínicos aumentados de tamaño. Esqueleto torácico sin lesiones traumáticas ni infiltrativas evidentes. Pequeñas hernias diafragmáticas bilaterales posteriores con contenido adiposo. Nódulo suprarrenal izquierdo de 20 mm., sin cambios.

IMPRESIÓN:
Control de pequeños nódulos pulmonares bilaterales, estables en tamaño. Enfisema pulmonar leve. Ateromatosis aórtica. Nódulo suprarrenal izquierdo, sin cambios.